TC de tórax

Hallazgos:
Vía aérea central permeable. Pulmones sin focos de condensación. Nódulo sólido en el segmento basal lateral del LII, que mide hasta 9 mm, sin cambios significativos (imagen 123). Nódulos cisurales izquierdos sin cambios. Nódulo en el segmento medial del LM, que mide 3 mm y no muestra variaciones (imagen 90). Nódulo sólido de 5 mm en el segmento basal anterior del LID, sin cambios (imagen 93). No aprecio otros nódulos sospechosos. Superficie pleural y pericárdica sin alteraciones. Grandes vasos mediastínicos y corazón de tamaño normal. Incidentalmente se aprecian defectos de llene endoluminal compatibles con trombos, en el origen de las arterias para los segmentos basales del LII. Dichos trombos ocupan parcialmente el lumen. No se aprecian adenopatías mediastínicas. En ventana ósea no se identifican lesiones óseas destructivas. Cateter de QMT con extremo distal en la vena cava superior derecha.

Impresión:
Signos de tromboembolismo pulmonar de aspecto reciente, en ramas arteriales para los segmentos basales del LII, sin signos de sobrecarga ventricular. Nódulos pulmonares sólidos, sin cambios significativos. NOTA: Paciente se realiza el examen en forma ambulatoria, dado los hallazgos se sugiere asistir a urgencias a la brevedad, y nos comunicamos con médico urgenciólogo quien se entera del caso y del diagnóstico.